Informe de TC de tórax

Hallazgos:
Árbol tráqueo-bronquial principal permeable. Grandes vasos mediastínicos de trayecto y calibre normal. Pulmones bien insuflados, Opacidades reticulares periféricos, de predominio bibasal, con áreas aislada en vidrio esmerilado. Bronquiectasias y bronquioloectasias por tracción en segmento superior y posterior del LID. Enfisema paraseptal basal izquierdo. No se identifica panal. Nódulo en segmento apico posterior del LSI de 6 mm. Nódulo en segmento posterior de 4 mm LII. No se observa derrame pleural. No se observa linfonodos mediastínicos aumentados de tamaño. Corazón aumentado de de tamaño. Calcificaciones parietales arco aórtico y calcificaciones coronarias

Impresión:
Hallazgos sugerentes de enfermedad pulmonar difusa, sin características de UIP. Podría corresponder a una NSIP primaria o secundaria. Nódulos pulmonares de aspecto indeterminado. Ateromatosis aortica y coronaria.